TC de tórax

Hallazgos:
Examen limitado por artefacto de movimiento respiratorio. Tráquea y bronquios centrales permeables. Opacidades mal delimitadas en vidrio esmerilado, en lóbulos inferiores y región central de los lóbulos superiores, que pueden corresponder a fenómenos hipoventilatorios. Opacidad confluente en el segmento posterior del lóbulo superior derecho, paracisural de 2.3 cm, que podría corresponder a un foco inflamatorio. Foco periférico de condensación de morfología nodular en el segmento antero medial del lóbulo inferior izquierdo, de 3 cm. No observo adenopatías mediastínicas. Corazón aumentado de tamaño.

Impresión:
Dos focos de opacidad del parénquima pulmonar de morfología nodular, pueden corresponder a fenómenos inflamatorios o lesiones secundarias, se sugiere controlar con tomografía no contrastada en seis semanas. Cardiomegalia.